Hallazgos: Vía aérea principal permeable. Tubo endotraqueal ubicado a 30 mm de la carina. Escasas secreciones alrededor del tubo. Se ha instalado un tubo de drenaje percutáneo con extremo distal ubicado en el espacio pleural lateral derecho. Disminución del derrame pleural derecho. Neumotórax residual leve. Discreta disminución del derrame pleural izquierdo moderado. Disminución del enfisema de partes blandas de la pared torácica. Atelectasias bibasales de menor cuantía que en examen previo. Sonda enteral con extremo distal en estómago. Catéter venoso central yugular derecho con extremo distal insinuado en vena cava superior. Sin otros cambios significativos que consignar.
Impresión: Hidroneumotórax derecho, de menor cuantía que en examen previo por disminución del componente líquido, actualmente laminar. Derrame pleural moderado a izquierda, de leve menor cuantía que en examen previo.